Hallazgos: Traquea y bronquios principales permeables. Presencia de secreciones mucosas en los bronquios del LID y del lóbulo medio. Moderado derrame pleural derecho multiloculado, asociado a atelectasia del LID. Leve enfisema paraseptal en los ápices pulmonares, mayor a derecha. Corazón de tamaño normal. No se observa derrame pericárdico. Tronco de la arteria pulmonar de 38 mm de diámetro. Ateromatosis cálcica aórtica. Masa hiliar derecha de 30 mm, que puede corresponder a adenopatía, con otras imágenes nodulares hiliares compatibles con adenopatías. No se observan linfonodos mediastínicos aumentados de tamaño. Nódulo tiroideo derecho de 8 mm. Esqueleto torácico sin alteraciones significativas.
Impresión: Moderado derrame pleural derecho multiloculado, asociado a atelectasia del LID. Masa hiliar derecha de 30 mm, que puede corresponder a adenopatía. Dilatación del tronco de la arteria pulmonar. Ateromatosis cálcica aórtica. Pequeño nódulo tiroideo derecho.